Hallazgos:
Arteria pulmonar adecuadamente contrastada, de calibre conservado. En el segmento basal posterior y basal lateral del lóbulo inferior derecho se observan defectos de llene compatibles con tromboembolismo pulmonar. Aorta de calibre conservado, con algunas placas de ateroma calcificadas en su pared. Corazón levemente aumentado de tamaño, con relación VD-VI menor que 1. Tráquea y bronquios principales permeables. No se observan adenopatías mediastínicas mayores de 10 mm. Hernia hiatal con ascenso de fondo gástrico a cavidad torácica. En el segmento medial del lóbulo medio derecho se observa una masa pulmonar de 3.6 cm de diámetro mayor; en este mismo lóbulo en el segmento lateral se observa un pequeño nódulo de 4 mm. Leve derrame pleural derecho. En los cortes abdominales se observa una masa probablemente de origen suprarrenal derecho, adenopatías y una gran lesión en relación al ligamento gastroesplénico, no caracterizable en esta fase de estudio. Además existe moderada cantidad de líquido libre perihepático. Llama la atención marcado desarrollo de circulación colateral hacia cadenas mamarias internas y arterias vertebrales.

Impresión diagnóstica:
TEP segmentario de segmentos basales posteriores y lateral derechos. Masa pulmonar en lóbulo medio derecho. Hernia hiatal. Ateromatosis cálcica aórtica. Los hallazgos descritos a nivel abdominal se sugieren estudiar dirigidamente con TAC de abdomen y pelvis con contraste.